Tomografía computada de tórax

Hallazgos:
Examen técnicamente adecuado, con correcta opacificación de la arteria pulmonar y sus ramas. No se observan defectos de llenado en el árbol arterial pulmonar. El tronco de la arteria pulmonar por una mide 30 mm de diámetro. Corazón de tamaño normal, con relación VD/VI > 1, con mayor diámetro del VD. No se observa engrosamiento ni derrame pericárdico. Linfonodo epicárdico izquierdo de 7 mm Aorta torácica de calibre normal. Troncos supraaórticos de calibre y trayecto normales. Marcada ateromatosis aortocoronaria, en troncos supraaórticos y en el origen de las ramas viscerales abdominales visibles. Múltiples adenopatías hiliares y mediastínicas parcialmente calcificadas, con mayor compromiso en regiones paratraqueales, preaórticas y subcarinales, la de mayor tamaño subcarinal que alcanza los 20 mm de diámetro. Árbol traqueo-bronquial principal permeable. Múltiples áreas de panalización de predominio subpleural y caudal, asociadas a áreas de retículo, discreto patrón en mosaico y a incontables nódulos pulmonares de hasta 8 mm, bilaterales, difusos y de distribución perilinfática. Existe además un nódulo sólido irregular asociado a áreas de retracción pulmonar en el segmento apical a derecha, que mide aproximadamente 25 mm. Algunas áreas de enfisema paraseptal y centrolobulillar en lóbulos superiores. Foco de condensación basal posterior izquierdo asociado a mínimo derrame pleural. Múltiples placas calcificadas en las superficies pleurales de distribución bilateral. Cambios degenerativos de la columna dorsolumbar. Nódulos suprarrenales bilaterales. Lesiones quísticas renales bilaterales. Adenopatías en hilio hepático, alguna calcificadas parcialmente, indeterminadas.

Impresión:
Examen sin evidencia de tromboembolismo pulmonar. Hallazgos compatibles con diagnóstico de silicosis. Nódulo apical derecho asociado a retracción pulmonar, que puede corresponder a un área de fibrosis progresiva masiva, menos probablemente a una masa. Enfermedad pulmonar fibrótica difusa, con patrón inconsistente con UIP, que probablemente esté en el contexto de silicosis conocida . Foco de condensación basal izquierdo asociado a mínimo derrame pleural. Acentuada ateromatosis aortocoronaria, en troncos supraaórticos y en el origen de las ramas visceral abdominales visibles. Nódulos suprarrenales bilaterales. Adenopatías en hilio hepático, algunas calcificadas parcialmente, indeterminadas.